TC DE TÓRAX
HALLAZGOS: Tubo traqueal bien posicionado. Tráquea y bronquios principales permeables. Pulmones poco insuflados, atelectasia pasiva de los segmentos basales de ambos lóbulos inferiores, asociado a derrame pleural bilateral de leve cuantía, no se identifica engrosamiento pleural. Aorta torácica y arteria pulmonar de calibre conservado. Corazón de tamaño normal, vía venosa yugular izquierda, yugular derecha y subclavia derecha con extremos en vena cava superior. No observo derrame pericárdico.
IMPRESIÓN DIAGNÓSTICA: Atelectasia parcial bibasal. Derrame pleural bilateral. Con respecto a estudio previo no se observan variaciones significativas.